TOMOGRAFÍA COMPUTADA DE TÓRAX

HALLAZGOS:
Vía aérea central principal permeable. No se identifican focos de condensación ni nódulos mayores de 6 mm. Densidades lineales, discreto retículo, tenue vidrio y bandas parenquimatosas subpleurales en el aspecto posterolateral de ambos campos pulmonares. Quiste aéreo de 7 mm con discreto engrosamiento de su pared y posiblemente con tenue calcificación parcial, ubicada en segmento basal posterior del lóbulo inferior izquierdo. Corazón de tamaño normal. Superficies pleurales y pericardio sin alteraciones. Grandes vasos mediastínicos de calibre y trayecto conservados. Leve calcificación en el arco aórtico. Linfonodos mediastínicos mayores de 10 mm. Dos finos rasgos lineales que interrumpen la cortical externa del quinto y sexto arco costal derechos, sugerentes de fractura, sin desplazamiento significativo.

IMPRESIÓN:
Rasgos de fractura del quinto y sexto arco costal derechos de aspecto reciente, no desplazadas. Hallazgos en parénquima pulmonar pueden estar en contexto enfermedad pulmonar intersticial incipiente o menos posiblemente por decúbito, por lo que se sugiere controlar (en prono) una vez resulto el cuadro actual. Imagen quística aérea en lóbulo inferior izquierdo, indeterminada. Se sugiere control de su evolución.